INFORME DE TC DE TÓRAX

DESCRIPCIÓN DE HALLAZGOS:
Tráquea y bronquios permeables, de calibre conservado. Parénquima pulmonar de estructura normal, sin focos de condensación ni nódulos sospechosos. Tenue aumento de densidad en vidrio esmerilado en ambos pulmones, inespecífico. Leve derrame pleural izquierdo. Grandes vasos de trayecto y calibre conservado. Arteriosclerosis aórtica y de arterias coronarias. Aumento de tamaño del ventriculo izquierdo. Pericardio sin alteraciones. Linfonodos hiliares y mediastínicos de tamaño normal. Suturas metálicas esternales.

IMPRESIÓN DIAGNÓSTICA:
Leve derrame pleural izquierdo. Tenue patrón en vidrio esmerilado en parénquima pulmonar, hallazgo inespecífico. Arteriosclerosis aórtica y coronaria.